TOMOGRAFÍA COMPUTADA DE TÓRAX

HALLAZGOS:
Se obtiene un contraste adecuado de la arteria pulmonar y sus ramas. No se observan defectos de llene sugerentes de trombo. Aorta de calibre normal. Cámaras cardíacas de tamaño discretamente aumentado. Árbol traqueo bronquial principal. En ambos pulmones se observa un compromiso difuso caracterizado por opacidades centrolobulillares en vidrio esmerilado nodulares y mal definidas, en algunas zonas más confluentes, con respeto de la periferia. Destaca la ausencia de septos engrosados y también la ausencia de aumento de grosor del intersticio axial peribroncovascular. No se observa derrame pleural.

IMPRESIÓN:
Examen negativo para tromboembolismo pulmonar. Enfermedad pulmonar difusa. Por la distribución centrolobulillar y la configuración nodular de las opacidades, considerar la posibilidad de neumonitis por hipersensibilidad. Parece menos probable un cuadro infeccioso o de congestión pulmonar.